Informe de TC de tórax

Hallazgos:
Análisis de arterias coronarias: El nacimiento de las arterias coronarias es normal. La dominancia es derecha. No se identifican placas calcificadas en las coronarias. Válvula aórtica: La medición del calcio en la válvula aórtica es de 273 UA, con apertura sistólica moderadamente limitada y un rafe que une los velos coronarios, pequeño orificio regurgitante central. Análisis del ventrículo izquierdo: El ventrículo izquierdo en 3 cámaras tiene un diámetro diastólico de 38 mm y sistólico de 22 mm. La pared septal mide 16 mm y la pared posterior 14 mm. Motilidad segmentaria ventricular izquierda conservada en sus tres tercios. FE (%) VFD (mL) VFS (mL) Gasto cardiaco (L/min) Masa (gr) 78 77 17 3,9 168 La impregnación del medio de contraste es homogénea, sin focos de hipodensidad. Válvulas mitral y aórtica de grosor conservado. El tracto de salida del ventrículo izquierdo es normal. Las medidas de la raíz aortica son las siguientes: · Anillo valvular: 26 x 18 mm · Región sinusal: 31 x 30 x 30 mm · Unión sino-tubular: 29 mm · Aorta ascendente: 33 x 34 mm El tronco de la arteria pulmonar mide 25 mm. Parénquima pulmonar visible sin alteraciones. Calcificación gruesa en pleura diafragmática izquierda.

Impresión:
Índice de Agatson de válvula aórtica 273 UA. Válvula aórtica bicúspide tipo 1 de Sievers con estenosis moderada. Hipertrofia concéntrica del VI. Función ventricular izquierda conservada.